Tomografía computada de tórax

Descripción de hallazgos:
Árbol traqueobronquial principal permeable. Parénquima pulmonar sin imágenes de condensación ni nódulos sospechosos. Opacidad basal derecha, de aspecto atelectásico. Imagen densa lineal subpleural en relación al segmento posterior del lóbulo superior derecho y subyacente a enfisema del aspecto posterior de la pared torácica derecha, hallazgo que puede corresponder a mínima lesión de la pleura visceral y del parénquima adyacente. Asocia leve a moderado enfisema de las partes blandas de la pared torácica derecha y en región cervical ipsilateral. No se identifican imágenes signos de derrame pleural ni neumotórax significativo Corazón de tamaño normal. Pericardio sin alteraciones. Grandes vasos mediastínicos de trayecto y calibre normales. No se observa linfonodos mediastínicos aumentados de tamaño. Adenopatía axilar izquierda de 16 mm. Rasgos de fractura en apófisis transversa izquierda de L1. Rasgo de fractura lineal en escápula derecha no desplazada, sin signos de consolidación

Impresión:
Imagen sugerente de mínima laceración pulmonar en el lóbulo superior derecho asociado a leve - moderado enfisema de las partes blandas de la pared torácica y en región cervical ipsilateral. Fractura de apófisis transversa izquierda de L1 y escapular derecha. Adenopatía axilar izquierda.